TC de tórax

Descripción de hallazgos:
Suturas de esternotomía continuas. Engrosamiento bronquial bilateral, mayor en el LSD. Grandes vasos mediastínicos de trayecto y calibre normal. Ateromatosis cálcica del arco aórtico. Pulmones bien insuflados, sin imágenes de condensación. Áreas parcheadas bilaterales en vidrio esmerilado, más destacado en ambos lóbulos superiores. Leves imágenes de enfisema. Atelectasia subsegmentaria en el lóbulo medio. No se observa derrame pleural. Leve engrosamiento pleural de la cisura mayor izquierda, de aspecto cicatricial No se observa linfonodos mediastínicos aumentados de tamaño. Corazón de tamaño normal. Válvula protésica.

Impresión diagnóstica:
Imágenes parcheadas bilaterales en vidrio esmerilado de aspecto inflamatorio inespecífico. Puede corresponder a una infección no bacteriana.